TC DE TÓRAX
DESCRIPCIÓN DE HALLAZGOS: Árbol tráqueo-bronquial principal permeable. Atelectasia parcial del lóbulo inferior derecho y atelectasias subsegmentarias en el lóbulo inferior izquierdo. Leve derrame pleural derecho y laminar a izquierda. Engrosamiento del intersticio axial bilateral, mayor en los lóbulo inferiores asociado a engrosamiento de algunos septos. Grandes vasos mediastínicos de calibre normal, con calcificaciones parietales aórticas, en troncos supraaórticos y arterias coronarias. Arteria subclavia derecha aberrante como variante anatómica. Linfonodos paracardiacos, paraesofágicos y retrocrurales derechos de hasta 4 mm. Corazón de tamaño normal. Pequeña hernia hiatal por deslizamiento. Linfonodos peripancreáticos y celiacos de hasta 7 mm. Adelgazamiento parenquimatoso renal izquierdo asociado a leve dilatación y engrosamiento parietal pieloureteral.
IMPRESIÓN: Derrame pleural derecho leve y laminar a izquierda. Atelectasia parcial del lóbulo inferior derecho. Algunos signos de edema intersticial pulmonar. Ateromatosis cálcica aórtica, de troncos supraaórticos y de arterias coronarias. Pequeña hernia hiatal.